Hallazgos: Vía aérea principal permeable. Opacidades en vidrio esmerilado bilaterales en todos los lóbulos, parcialmente confluentes, de distribución centrolobulillar y predominio perihiliar. Se asocia a engrosamiento septal liso bilateral. Mínimo derrame pleural bilateral. Corazón aumentado de tamaño. Leve derrame pericárdico. Ateromatosis coronaria. Grandes vasos mediastínicos de calibre normal. No se identifican adenopatías. Esqueleto torácico sin lesiones traumáticas ni destructivas. Tiroides no visualizada. Clip quirúrgico paratraqueal posterosuperior izquierdo.
Impresión: Compromiso pulmonar con patrón inespecífico para neumonía por COVID-19, por lo que se debe incluir este y otros diagnósticos diferenciales de ocupación alveolar. Mínimo derrame pleural bilateral. Cardiomegalia. Leve derrame pericárdico. Ateromatosis coronaria.